Tomografía computada de tórax

Descripción de hallazgos:
Adenopatías mediastínicas en las cadenas mamarias internas, paracardíacas, prevasculares y compartimiento medio (paratraqueales, precarinales , subcarinales , aortopulmonares). Las adenopatías de la cadena mamaria interna miden 1,4 cm. a derecha y 1,3 cm. a izquierda. Las adenopatías paracardíacas miden 1,37 y 1 cm. (las dos mayores). La paratraqueal derecha de mayor tamaño mide 2,1 cm. La paratraqueal inferior izquierda de mayor tamaño mide 2,2 cm. La precarinal mide 2,4 cm. La aortopulmonar de mayor tamaño mide 1 cm. La prevascular de mayor tamaño mide 1,4 cm. La subcarinal mide 2,8 cm. Adenopatías hiliares bilaterales más evidentes a derecha (1,3 cm. a derecha y 0,8 cm. a izquierda). Adenopatías axilares bilaterales. Grandes vasos mediastínicos sin alteraciones. Calcificaciones parietales aórticas. Cámaras cardíacas de tamaño normal. No se observa derrame pericárdico. Pulmones bien insuflados. No se observan focos de condensación. No identifico nódulos pulmonares.